TOMOGRAFÍA COMPUTADA DE TÓRAX
HALLAZGOS: Examen limitado por artefacto de movimiento respiratorio, en estas condiciones se observa: Secreciones traqueales y en bronquio principal izquierdo. Reticulaciones subpleurales, con panalización en LID, LM y, en menor medida, del LII, de predominio peribroncovascular, que ha aumentado respecto a TC previo, asociado a bronquiectasias por tracción, mayores en LSD y língula. Condensaciones peribroncovasculares y extensas opacidades en vidrio esmerilado que comprometen todos los lóbulos, de predominio derecho. Derrame pleural moderado a derecha. Derrame pericárdico leve. Corazón de tamaño aumentado. Marcada calcificación valvular aórtica. Dilatación del tronco de la arteria pulmonar de hasta 31 mm, así como de sus ramas para los lóbulos inferiores. Resto de los grandes vasos mediastínicos calibre normal. Calcificaciones parietales de la aorta y de sus ramas, así como de las arterias coronarias. Adenopatías mediastínicas para y retrotraqueales y prevasculares de hasta 12 mm, algunas parcialmente calcificadas. Cambios degenerativos de la columna dorsal. No se observa lesiones óseas destructivas.
IMPRESIÓN: Progresión de enfermedad pulmonar difusa con elementos fibróticos, con extensas opacidades en vidrio esmerilado y focos de condensación, lo que pudiese traducir exacerbación o infección sobreagregada. Derrame pleural derecho moderado. Derrame pericárdico leve. Cardiomegalia y signos de valvulopatía aórtica. Signos de hipertensión pulmonar, de probable origen secundario a EPD. Ateromatosis aortocoronaria. Adenopatías mediastínicas.